Hallazgos: Se obtuvo adecuada representación del territorio arterial pulmonar con la inyección de contraste endovenoso. Se demuestra adecuada permeabilidad hasta el nivel segmentario-subsegmentario. Tronco de la arteria pulmonar de calibre normal. Ventrículo derecho de calibre normal. Hay una compresión significativa de la aurícula derecha producto de una gran hepatomegalia y elevación del hemidiafragma derecho. Aorta torácica de calibre y trayecto normal. No observo adenopatías mediastínicas. Arbol tráqueo bronquial principal permeable. Mínimo enfisema. Nódulo de 3 mm. en plano cisural mayor derecho. Derrame pleural leve a derecha.
Impresión diagnóstica: Sin evidencias de tromboembolismo pulmonar. Compresión de la aurícula derecha por hepatomegalia. Fenómenos atelectásicos de la base pulmonar derecha por elevación del hemidiafragma.